TOMOGRAFÍA COMPUTADA DE TÓRAX
HALLAZGOS: Tráquea y bronquios principales permeables, engrosamiento difuso de las paredes bronquiales. Persiste moderado enfisema pulmonar de distribución mayormente centrolobulillar y predominio en lóbulos superiores, sin cambios significativos. Escaso patrón reticular subpleural en segmentos basales de los lóbulos inferiores, mayor a derecha. La adquisición en espiración demostró moderado atrapamiento aéreo especialmente hacia lóbulo medio. Opacidad nodular de 6mm en LSI, en contacto con la pleura (imagen 41), sin cambios. Corazón de tamaño normal. Grandes vasos mediastínicos de trayecto y calibre normales. Ateromatosis calcificada del arco y aorta descendente. No observo linfonodos mediastínicos aumentados de tamaño. Esqueleto torácico sin lesiones traumáticas ni infiltrativas evidentes.
IMPRESIÓN: Moderado enfisema, y signos de bronquiolitis respiratoria con fibrosis, sin cambios significativos. Leve engrosamiento de las paredes bronquiales y áreas de atrapamiento aéreo, concordante con alteración de la vía aérea, en el espectro de patología vinculada al hábito tabáquico. Nódulo pulmonar de comportamiento benigno (estable por más de 2 años). Ateromatosis aortica.